Hallazgos: Tráquea y bronquios principales permeables, de tamaño normal. Persisten imágenes nodulares en pared anterior de tráquea, sin cambios. Algunos tapones mucosos en vía aérea distal de lóbulos superiores. Pulmones adecuadamente insuflados. Sin condensación, derrame pleural ni neumotórax. Nódulos pulmonares de características compatibles con linfonodos intrapulmonares, sin variación respecto estudio previo (imagenes 104 y 120). Persiste leve dilatación de las arterias bronquiales. No se observa linfonodos mayores de 10 mm. Grandes vasos mediastínicos de trayecto y calibre normal. Corazón de tamaño normal. Cambios degenerativos de columna vertebral. Esqueleto torácico sin lesiones infiltrativas.
Impresión diagnóstica: Estudio sin hallazgos de significado patológico.